Antecedentes clínicos:
Cáncer gástrico en tratamiento. Se cuenta con informe de tomografía de febrero de 2018.

Descripción de hallazgos:
Vía aérea principal permeable. Bronquiectasias cilíndricas en relación con bandas pleuroparenquimatosas retráctiles apicales derechas y pequeños nódulos calcificados. No se observa focos de condensación. Nódulos pulmonares sólidos de 3 mm en el segmento lateral del lóbulo medio (imagen 142) y de 5 mm en el segmento medial del lóbulo medio (imagen 170), no descritos en examen previo. No se observa derrame pleural. Grandes vasos mediastínicos permeables y de calibre conservado. Corazón de tamaño normal, no se observa derrame pericárdico. Adenopatías axilar derecha y paraesofágica derecha de hasta 10 mm. Dilatación de arterias bronquiales desde el segmento proximal de la aorta descendente hasta 3.7 mm. Reservorio quimioterapia en región pectoral izquierda, con extremo distal de catéter en vena cava superior. No se observan lesiones óseas infiltrativas.

Impresión diagnóstica:
Pequeños nódulos pulmonares del lóbulo medio, de naturaleza indeterminada. Cambios de aspecto secuelar en el lóbulo superior derecho. Dilatación de arterias bronquiales.